Hallazgos: Árbol traqueo-bronquial principal permeable. No se observa imágenes de condensación ni nódulos mayores de 5 mm. Superficies pleurales y pericardio sin alteraciones. Corazón de tamaño normal. Ateromatosis coronaria. Grandes vasos mediastínicos de trayecto y calibre normales. No se observa linfonodos mediastínicos mayores de 10 mm. Engrosamiento parietal asimétrico del esófago cervical, con obliteración casi completa del lumen a este nivel. Secuela de fractura del arco posterior de la undécima costilla izquierda. No se observa lesiones óseas infiltrativas evidentes.
Impresión diagnóstica: Examen sin hallazgos de diseminación intratorácica. Engrosamiento parietal esofágico, compatible con diagnostico de referencia.